Tomografía computada de tórax

Hallazgos:
Vía aérea principal permeable. No se observa imágenes de condensación. Pequeña imagen nodular poligonal subpleural en el lóbulo medio, que puede corresponder a un linfonodo intrapulmonar. No se observa derrame pleural ni neumotórax. Grandes vasos mediastínicos de calibre y trayecto conservados. Corazón de tamaño normal. Linfonodos mediastínicos e hiliares de tamaño normal.

Impresión:
Examen sin hallazgos de significado patológico.